Tomografía computada de tórax
Hallazgos: No se observan cambios en el tamaño de la masa hiliar derecha visualizada en exámenes previos. Persisten totalmente ocluidos los bronquios para el segmento anterior y posterior del lóbulo superior derecho. El resto de los bronquios se observan permeables. La masa mediastínica anterior ha disminuido de tamaño, actualmente mide 2.8 cm. Persisten los signos de enfisema y enfermedad intersticial sin variaciones. No se observa aparición de nódulos pulmonares. Glándulas suprarrenales normales. No se observan lesiones óseas.
Impresión diagnóstica: Control neoplasia pulmonar sin cambios significativos al comparar con estudio previo.